TOMOGRAFÍA COMPUTADA DE TÓRAX

ANTECEDENTES CLÍNICOS:
Control.

HALLAZGOS:
Tráquea y bronquios permeables, de calibre normal. Leve engrosamiento bronquial bilateral. Enfisema pulmonar centrolobulillar y paraseptal mayor en la regiones superiores. Leve aumento atenuación en vidrio esmerilado del lóbulo superior izquierdo, residual. Banda atelectásica en el lóbulo inferior izquierdo. No se observa derrame pleural. Aorta torácica trayecto y calibre conservado. Leve aumento calibre del tronco de la arteria pulmonar, mide 31 mm. Corazón de tamaño normal. No se observan linfonodos hiliares o mediastínicos aumentados de tamaño. No se identifican lesiones óseas.

IMPRESIÓN DIAGNÓSTICA:
Enfisema pulmonar. Bandas atelectásicas basales izquierdas. Aumento de calibre del tronco de la arteria pulmonar.